Informe de TC de tórax

Hallazgos:
Artefactos de movimiento que limitan la interpretación de los hallazgos del parénquima pulmonar. No se observan focos de condensación ni signos de enfermedad intersticial. Discreto derrame pleural izquierdo. Grandes vasos de configuración y calibre normal. Corazón aumentado de tamaño. Sonda marca paso con electrodos en aurícula, ventrículo y seno coronario. Pericardio normal.

Impresión:
Examen sin hallazgos sugerentes de neumonía. Discreto derrame pleural izquierdo. Cardiomegalia.